Informe de TC de tórax
Antecedentes: Sepsis sin foco, múltiples colecciones abdominales. Se cuenta con un TC de tórax del septiembre de 2017.
Hallazgos: Vía aérea principal permeable. Traqueostomía bien posicionada. Leve dilatación bronquial cilíndrica de lóbulos inferiores. Tapones mucosos bronquios segmentarios y subsegmentarios de los lóbulos inferiores y del lóbulo superior derecho. Atelectasia parcial del lóbulo inferior derecho y en banda en el lóbulo inferior izquierdo. No se observa nódulos sospechosos. No se observa derrame pleural. Grandes vasos mediastínicos permeables y de calibre conservado. Catéter central izquierdo con extremo distal en vena cava superior. Corazón de tamaño conservado. No se observa derrame pericárdico. Linfonodos mediastínicos de tamaño normal. Sonda enteral avanzada a abdomen. Esqueleto torácico sin lesiones infiltrativas. Secuelas de fracturas en arcos costales anteriores bilaterales.
Impresión diagnóstica: Atelectasia parcial del lóbulo inferior derecho. Bronquiectasias cilíndricas en lóbulos inferiores.